Tomografía computada de tórax
Hallazgos: Árbol tráqueo-bronquial principal permeable. No se observa imágenes de condensación ni nódulos sospechosos. Pleura sin alteraciones. Corazón de tamaño normal. Pericardio sin alteraciones. Grandes vasos mediastínicos de trayecto y calibre normal. No se observa linfonodos mediastínicos aumentados de tamaño. Lesión hipodensa tiroidea izquierda. Lesión de cuarta costilla derecha, de bordes geográficos, con insuflación de la cortical y matriz en vidrio esmerilado, sin reacción perióstica, compatible con displasia fibrosa.
Impresión: Examen sin hallazgos de significado patológico.